TC de tórax

Descripción de hallazgos:
Vía aérea central principal permeable. Discreto engrosamiento bronquial en ambos lóbulos inferiores. No se identifican focos de condensación ni nódulos pulmonares de aspecto sospechoso. Pequeños nódulos calcificados de hasta 3 mm en lóbulos inferiores, benignos. Grandes vasos mediastínicos de calibre y trayecto conservados. Superficies pleurales y pericardio sin alteraciones. Corazón de tamaño normal. No se identifican adenopatías mediastínicas. Esqueleto torácico sin lesiones de agresivas evidentes. Gran hernia hiatal por deslizamiento, con ascenso del fondo gástrico al tórax.

Impresión diagnóstica:
Hernia hiatal.